TC de tórax
Hallazgos: Árbol tráqueo-bronquial principal permeable. Grandes vasos mediastínicos de trayecto y calibre normal. Pulmones bien insuflados, sin imágenes de condensación. En el lóbulo superior derecho se observa tres nódulos supbleurales, menores a 3 mm de diámetro. En el lóbulo medio se observa tres nódulos pulmonares de 2 mm de diámetro, todos supbleurales. En el lóbulo inferior derecho se observa dos nódulos pulmonares de 2 mm de diámetro. En el lóbulo superior izquierdo se observa dos nódulos pulmonares de 2 y 3 mm de diámetro, uno de ellos subpleural. En el lóbulo inferior izquierdo se observa un nódulo de 3 mm de diámetro. Cambios quirúrgicos en el hemitórax derecho. Bandas atelectásicas subsegmentarias en el LSD y medio. No se observa derrame pleural ni neumotórax. Linfonodos mediastínicos subcarinales de hasta 10 mm. Corazón de tamaño normal.
Impresión: Cambios quirúrgicos en el hemitórax derecho. Pequeños nódulos pulmonares bilaterales de naturaleza indeterminada, sin cambios significativos respecto a examen de enero del 2010.